TC de tórax
Hallazgos: Obs síndrome aórtico, sospecha de vasculitis. Hallazgos. Aorta torácica de calibre normal. No se observa hematoma intramural, engrosamientos parietales ni flap de disección. Tampoco se identifica alteraciones del tejido adiposo periaórtico. Orígenes de troncos supraaórticos, tronco celíaco, arteria mesentérica superior y arterias renales permeables y de calibre conservado. Origen de arterias coronarias normal en los senos de Valsalva. Cámaras cardíacas de tamaño normal. Mínima cantidad de líquido pericárdico en el receso superior. Tronco de la arteria pulmonar de calibre normal, sin trombos en las ramas principales. No se identifica adenopatías mediastínicas. Derrame pleural laminar derecho. Vía aérea principal permeable. No se observa focos de condensación ni nódulos pulmonares sospechosos. Esqueleto torácico sin lesiones destructivas. Disminución difusa de la densidad hepática, compatible con esteatosis.
Impresión: Derrame pleural laminar derecho.